Tomografía computada de tórax
Descripción de hallazgos: Sospecha de tromboembolismo pulmonar. Hallazgos. Contraste adecuado de la arteria pulmonar y sus ramas, no se identifica defectos de llenado sugerentes de trombos. Tronco de la arteria pulmonar de calibre normal. Corazón de tamaño normal, no se observa derrame pericárdico. Dilatación de la aorta ascendente proximal, mide 40 mm. No se observaron adenopatías ni derrame pleural. Vía aérea principal permeable. No se observa condensaciones ni nódulos pulmonares de carácter sospechoso. Sin lesiones óseas de carácter agresivo. Imágenes focales hipodensas hepáticas de hasta 5 cm, de aspecto quístico.
Impresión: Sin evidencia tromboembolismo pulmonar. Dilatación de aorta ascendente.